TC de tórax
Descripción de hallazgos: Examen técnicamente adecuado, con buena opacificación de la arteria pulmonar y sus ramas. No se observan defectos de llene en el árbol arterial pulmonar compatibles con trombos. Tronco de arteria pulmonar de 27 mm de diámetro. Cámaras cardíacas de tamaño conservado, con relación VD/VI menor a 1. Escasas calcificaciones coronarias. Grandes vasos mediastínicos de calibre y trayecto conservado. No se identifican adenopatías mediastínicas. Árbol traqueo-bronquial principal permeable. Extensas opacidades predominantemente condensantes y algunas en vidrio esmerilado difusas, de predominio periférico en todos los lóbulos y hacia las bases. Engrosamiento septal liso en el lóbulo superior izquierdo. Superficies pleurales y pericardio sin alteraciones. Esqueleto torácico sin lesiones traumáticas ni destructivas.
Impresión diagnóstica: Examen negativo para tromboembolismo pulmonar. Extensas opacidades pulmonares condensantes y algunas en vidrio esmerilado difusas, de predominio periférico y hacia las bases, altamente sugerentes de neumonía COVID 19.